Hallazgos:
Árbol traqueo-bronquial principal permeable. No se observa imágenes de condensación ni nódulos sospechosos. Enfisema centrolobulillar bilateral, leve. Superficies pleurales y pericardio sin alteraciones. Corazón de tamaño normal. Ateromatosis coronaria. Grandes vasos mediastínicos de trayecto y calibre normales. Aorta elongada, con placas ateromatosas calcificadas en el arco aórtico y aorta descendente. No se observan linfonodos mediastínicos aumentados de tamaño. Esqueleto torácico sin lesiones infiltrativas. Quiste simple renal derecho, parcialmente visualizado, de hasta 51 mm.

Impresión:
Leve enfisema pulmonar. Ateromatosis cálcica aórtica y coronaria.